Informe de TC de tórax
Descripción de hallazgos: Tráquea y bronquio fuente permeables. Grandes vasos mediastínicos de calibre y trayecto conservado. Pulmones bien insuflados. Los nódulos pulmonares descritos previamente no presentan cambios de morfología ni tamaño. SEGMENTO 13/06/20112 (mm) 19/01/2012 Anterior del LSD 4.3 4.3 Medial lóbulo medio 3.5 3.5 Lateral lóbulo medio 3 3 Lateral LII 4.2 4.2 Lateral LII 3.5 3.5 No se observa derrame pleural ni neumotórax. Linfonodos mediastínico de tamaño conservado. Corazón de tamaño conservado.
Impresión diagnóstica: Nódulos pulmonares de aspecto indeterminado, sin variaciones con respecto a estudio previo. .